Informe de TC de tórax

Hallazgos:
Vía aérea principal con estenosis traqueal que ocluye el lumen. Traqueostomía en pared torácica anterior. Patrón de atenuación en vidrio esmerilado de predominio basal posterior, posiblemente por hipoinsuflación. Atelectasia curvilínea en zona posterior de pulmón derecho. Superficies pleurales y pericardio sin alteraciones. Corazón de tamaño normal. Grandes vasos mediastínicos de trayecto y calibre normales. No se observan linfonodos mediastínicos aumentados de tamaño.

Impresión:
Estenosis traqueal.